TC DE TÓRAX
HALLAZGOS: Tráquea y bronquios de calibre normal, permeables. Granuloma calcificado de 2 mm en língula. No se identifican áreas de condensación ni imágenes de compromiso intersticial. No hay evidencias de derrame pleural. Corazón de tamaño normal. Pericardio fino Arteria pulmonar de calibre conservado. Aorta y vasos supraaorticos de calibre normal. Pequeña placa calcificada en el arco aortico. No se identifican adenopatías mediastínicas ni axilares. Pequeñas calcificaciones de partes blandas adyacentes a ambas cabezas humerales. Leves cambios degenerativos de la columna dorsal
IMPRESIÓN: Ateromatosis aórtica leve. Leves cambios degenerativos de la columna dorsal. Tendinopatía cálcica periarticular de ambos hombros.